Tomografía computada de tórax

Descripción de hallazgos:
Se realiza adquisición helicoidal desde la base del cuello hasta la sínfisis pubiana tras la administración de medio de contraste yodado endovenoso. La aorta torácica se observa permeable, de calibre conservado, sin dilataciones patológicas ni imágenes sugerentes de disección. Tronco celiaco, arteria mesentérica superior e inferior se observan permeables y de calibre conservado. Tráquea y bronquios principales permeables, sin defectos endoluminales ni salientes de perfil. Ambos pulmones se observan adecuadamente insuflados sin imágenes sugerentes de condensación pulmonar ni derrame pleural. Cavidades cardiacas aumentadas de tamaño, a expensas de crecimiento de cavidades izquierdas. No se observan signos de derrame pericárdico. No se observan adenopatías hiliares ni mediastínicas. Hígado de forma, tamaño y densidad tomográfica conservada. No se observa lesiones focales hepática. Vesícula biliar escasamente distendida de pared fina. Vía biliar intra y extrahepática fina. Eje porto mesentérico permeable. Páncreas, bazo y glándulas suprarrenales se observan sin alteraciones. Ambos riñones se encuentran normosituados, concentran el medio de contraste en forma simétrica, presentando áreas bilaterales de nefrograma estriado, de aspecto inflamatorio. No se observa imágenes de nefrolitiasis, hidronefrosis ni colecciones perirrenales. Espacios perirrenales sin alteración. Uréteres finos, sin cálculos. Vejiga parcialmente distendida, de pared fina y contenido homogéneo. Aumento de tamaño prostático. La próstata mide 5 cm de diámetro transverso. Estómago colapsado de pared no evaluable. No se observa dilatación patológica de asas intestinales. Marco cólico de ubicación habitual, sin zonas de engrosamiento parietal. No se observa líquido libre intraabdominal ni adenopatías retroperitoneales mayores de 10 mm.

Impresión:
Examen negativo para disección aórtica. Zonas de nefrograma estriado en ambos riñones de aspecto inflamatorio que se sugiere estudiar en forma dirigida.